TC de tórax
Hallazgos: Arbol tráqueo bronquial principal permeable. Nódulo de 5 mm. de diámetro en el núcleo del lóbulo superior derecho. Densidades reticulares periféricas en ambos pulmones que posiblemente corresponden a cambios regresivos relacionados con la edad de la paciente. Dilatación del tronco de la arteria pulmonar que alcanza 3.5 cm. La arteria interlobar izquierda se observa disminuida de calibre. No se observa linfonodos mediastínicos aumentados de tamaño. Placas calcificadas en las paredes aórticas. En ambos lóbulos inferiores se observa un patrón de atenuación en mosaico, asociado a discreta dilatación cilíndrica de algunas estructuras bronquiales. Placas calcificadas en las paredes aórticas y algunas ramas supraaórticas.
Impresión: Nódulo de naturaleza indeterminada en el lóbulo superior derecho. Ateromatosis cálcica aórtica. Dilatación del tronco de la arteria pulmonar, posiblemente manifestación de hipertensión pulmonar. La asociación con patrón de atenuación en mosaico hace plantear la posibilidad de TEP crónico.